TC DE TÓRAX

HALLAZGOS:
Tráquea y bronquios principales permeables, de calibre normal. Extensos focos en vidrio esmerilado de predominio periférico con áreas de relleno alveolar en todos los lóbulos pulmonares. Foco de condensación - Atelectasia en los segmentos basales posteriores y lateral del lóbulo inferior izquierdo. Bandas parenquimatosas en ambos lóbulos inferiores. No se observa derrame pleural ni neumotórax. Adenopatía paratraqueal derecha inferior y subcarinal de hasta 13 mm de diámetro en el eje menor. Corazón de tamaño normal. Sin derrame pericárdico. Calcificaciones en los vasos coronarios. Grandes vasos mediastínicos de trayecto y calibre normal. Placas parietales calcificadas en aorta. Esqueleto torácico sin lesiones infiltrativas ni traumáticas evidentes. Cambios degenerativos de la columna vertebral. Incurvación escoliótica de convexidad izquierda. Incidentalmente se identifica disminución difusa de la densidad del parénquima hepático, sugerente esteatosis.

IMPRESIÓN:
Hallazgos descritos altamente sugerentes de neumonía por covid-19. Adenopatías mediastínicas. Ateromatosis aortocoronaria. Esteatosis hepática.